TOMOGRAFÍA COMPUTADA DE TÓRAX
HALLAZGOS: Arbol traqueobronquial principal de calibre conservado y permeable. No se identifican masas pulmonares. No hay derrame pleural ni neumotórax. Aorta torácica, tronco de arteria pulmonar y troncos arteriales supraaórticos de calibres conservados y permeables. Algunas placas cálcicas parietales aórticas. Corazón de tamaño normal sin derrame pericárdico. Calcificaciones a nivel de arterias coronarias. No se observan adenopatías mediastínicas. En la musculatura paravertebral se observa una masa de 62 x 58 x 48 mm con líquido en su interior. Destrucción de las apófisis espinosa de T3, T4 y parcialmente T5; y la lámina y apófisis tranversa de T3
IMPRESIÓN: Masa dorsal neoplásica con compromiso óseo y de partes blandas. Ateromatosis cálcica aórtica y de arterias coronarias.